TC de tórax
Hallazgos: Examen técnicamente adecuado, con buena opacificación de la arteria pulmonar y sus ramas. No se observan defectos de llene endovasculares en el árbol arterial pulmonar compatibles con trombos. Tronco de la arteria pulmonar de 31 mm de diámetro. Dilatación ventricular izquierda que alcanza los 62mm de diámetro transverso, especialmente de su tercio apical, el que presenta adelgazamiento de la pared. Relación VD/VI < 1. Stent en arteria coronaria descendente anterior. Aorta de calibre normal. Placas de ateroma en troncos supraaórticos. Linfonodos mediastínicos aumentados de tamaño hasta 16 mm en la región subcarinal e hiliares bilaterales hasta 13 mm. Superficies pleurales y pericardio sin alteraciones. Árbol traqueo-bronquial principal permeable. Pulmones con patrón en mosaico bilateral, con opacidades en vidrio esmerilado de distribución bilateral y difusa y un extenso foco de condensación con halo en vidrio esmerilado en el lóbulo superior izquierdo, principalmente en el segmento lingular. Leve engrosamiento septal y del intersticio axial bilateral. En el segmento posterior del lóbulo superior izquierdo se identifican dos nódulos sólidos de 4 y 5mm (img 67 y 76) Esqueleto torácico sin lesiones de aspecto agresivo.
Impresión: Examen sin evidencias de tromboembolismo pulmonar. Foco de condensación del lóbulo superior izquierdo. Adenopatías mediastínicas e hiliares. Signos de edema pulmonar. Vidrio esmerilado bilateral, que puede estar en contexto de edema o ser de origen inflamatorio. Nódulos pulmonares izquierdos de naturaleza indeterminada Dilatación del ventrículo izquierdo.